Informe de TC de tórax
Descripción de hallazgos: Artefacto hipoinsuflación y movimiento. Tráquea y bronquios principales permeables. Foco de condensación en los segmentos basales del lóbulo inferior derecho. Además existen otras opacidades de relleno alveolar y nódulos centrolobulillares bilaterales, de configuración en árbol en brote, más evidentes en segmentos posteriores de ambos lóbulos superiores, lóbulo inferior izquierdo, lóbulo medio y língula. Se asocia engrosamiento bronquial en relación al foco de condensación y de relleno alveolar. Corazón marcadamente aumentado de tamaño. Dispositivo de marcapasos en región pectoral izquierda, con extremo distal del electrodo en tejido adiposo epipericárdico adyacente al VD. No se asocia a colecciones ni cambios inflamatorios. Pericardio fino, sin derrame. Calcificaciones en vasos coronarios. Derrame pleural laminar bilateral. Aorta torácica de calibre conservado, con calcificaciones parietales. Troncso arteriales supraaórticos de origen convencional, con calcificaciones. Tronco de la arteria pulmonar levemente dilatado, mide 33 mm. No identifico linfonodos mediastínicos mayores de 10 mm. Esqueleto torácico sin lesiones agresivas evidentes. Secuelas de fracturas en arcos costales anteriores derechos.
Impresión diagnóstica: Foco de condensación basal derecho y múltiples imágenes de relleno alveolar y nódulos centrolobulillares bilaterales de aspecto inflamatorio infeccioso (neumonía multifocal). Derrame pleural laminar bilateral. Cardiomegalia. Dilatación del tronco de la arteria pulmonar. Ateromatosis aortocoronaria y de vasos supraaórticos.